Hallazgos:
Tráquea y bronquios principales permeables. Parénquima pulmonar regularmente expandido, con moderado enfisema de distribución centro lobulillar y paraseptal y predominio en lóbulos superiores. En el segmento basal posterior del lóbulo inferior izquierdo se ve una masa periférica de 2.9 x 4 cm, que realza con el medio de contraste de manera bastante homogénea, presenta escasas calcificaciones en su espesor, en su periferia las estructuras broncovasculares se incurvan y convergen en forma de “ cola de cometa”. Extensas placas pleurales bilaterales, la mayoría calcificadas. No observo adenopatías mediastínicos. La aorta torácica es marcadamente tortuosa, presenta una leve dilatación post istmica, que alcanza 3.5 cm, y cambios ateromatosos moderados del arco y segmento descendente. Corazón de tamaño normal. Calcificaciones coronarias.

Impresión:
Compatible con enfermedad pleural por exposición al asbesto. Masa del lóbulo inferior izquierdo con morfología de atelectasia redonda, no ha variado significativamente respecto a estudio previo. Cambios ateromatosos de la aorta torácica con una leve dilatación post itmica.